Tomografía computada de tórax

Hallazgos:
Examen técnicamente adecuado, con buena opacificación de la arteria pulmonar y sus ramas. Gran defecto de llene compatible con trombo que en la bifurcación de la arteria pulmonar y se extiende a la rama pulmonar izquierda, a ramas de segmentos inferiores y rama lingular. Tronco de la arteria pulmonar de 24 mm de diámetro. Cámaras cardiacas de tamaño conservado, con relación VD/VI menor 1. Aorta de calibre y trayecto conservado en el tórax. No se observan linfonodos mediastínicos mayores de 10 mm. Leve derrame pleural bilateral. Superficies pericardica sin alteraciones. Árbol traqueo-bronquial principal permeable. Atelectasias subsegmentarias bibasales. Opacidades en vidrio esmerilado en el lóbulo inferior izquierdo y en segmento lingular. Múltiples nódulos pulmonares bilaterales, el mayor de 4 mm en el lóbulo medio (imagen 146) Esqueleto torácico sin lesiones traumáticas ni infiltrativas evidentes. Enfisema de partes blandas adyacente al trayecto del catéter venoso central.

Impresión diagnóstica:
Tromboembolismo pulmonar en la bifurcación de la arteria pulmonar, con mayor extensión a izquierda, asociado a compromiso parenquimatoso que puede corresponder a zonas de infarto o hemorragia alveolar. No se observan signos de sobrecarga del ventrículo derecho. Derrame pleural bilateral, leve. Nódulos pulmonares bilaterales, indeterminados. Enfisema de partes blandas adyacente al trayecto del catéter venoso central.